Informe de TC de tórax

Hallazgos:
Se logra adecuado contraste a nivel de arteria pulmonar y ramas segmentarias. Se observan numerosos defectos de llene, en las ramas de los segmentos apicoposterior, anterior y singular del LSI, rama del segmento posterior del LII, y comprometiendo todos los segmentos del LSD, LM y LID, sugerentes de trombos. Arteria pulmonar a nivel de la bifurcación de calibre normal. Cámaras cardiacas de tamaño normal, sin desviación de septo y con relación VD/VI menor a 1. Árbol tráqueo-bronquial principal permeable. Grandes vasos mediastínicos de trayecto y calibre normal. Pulmones bien insuflados, con múltiples focos de condensación en los segmentos lateral del lóbulo medio y segmento lateral del LID. Atelectasias subsegmentarias basales posteriores, segmento singular y lóbulo medio. Nódulo pulmonar de 2 mm, en el segmento apical del LSD. No se observa derrame pleural. No se observa linfonodos mediastínicos aumentados de tamaño. En el tercio medio del riñón izquierdo se observa u defecto en cuña, compatible con infarto renal. Nódulo tiroídeos, el mayor de ellos de 7 mm.

Impresión diagnóstica:
Tromboembolismo pulmonar multisegmentario, asociado a focos de condensación periféricos compatible con infartos pulmonares. Pequeño infarto renal izquierdo. Nódulo pulmonar en el segmento apical del LSD, de características indeterminadas. Nódulo tiroídeos